Tomografía computada de tórax

Hallazgos:
Examen técnicamente adecuado, con buena opacificación de la arteria pulmonar y sus ramas. No se observan defectos de llene en el árbol arterial pulmonar compatibles con trombos. Tronco de la arteria pulmonar de 18 mm de diámetro. Cámaras cardiacas de tamaño conservado, con relación VD/VI menor a 1. Superficie pericárdica sin alteraciones. Grandes vasos mediastínicos de calibre conservado. Mínimas placas de ateroma calcificadas aórticas. No se observan linfonodos mediastínicos ni axilares aumentados de tamaño. No se observa derrame pleural. Árbol traqueo-bronquial principal permeable. Múltiples opacidades en vidrio esmerilado, predominantemente periféricas, en todos los lóbulos pulmonares, con algunos focos de condensación y bandas parenquimatosas. En esqueleto torácico no se observan lesiones óseas destructivas. Cambios degenerativos dorsales. Diminución de la densidad parenquimatosa hepática en forma difusa.

Impresión diagnóstica:
Examen sin evidencias de tromboembolismo pulmonar. Neumonía multifocal, con hallazgos altamente sospechosos de neumonía por COVID-19. Mínima ateromatosis aórtica. Esteatosis hepática.